TC de tórax

Hallazgos:
Examen técnicamente adecuado, con buena opacificación de la arteria pulmonar y sus ramas. No se observan defectos de llene en el árbol arterial pulmonar compatibles con trombos de tipo agudo ni crónico. Tronco de la arteria pulmonar de 25 mm de diámetro. Cámaras cardiacas de tamaño conservado, con relación VD/VI < 1. No se observa derrame pericárdico. Aorta de calibre normal. No se observan linfonodos mediastínicos aumentados de tamaño. No se identifica derrame pleural ni neumotórax. Árbol traqueo-bronquial principal permeable. Pulmones sin imágenes de condensación ni nódulos sospechosos. Bandas atelectásicas bibasales. Esqueleto torácico sin lesiones traumáticas ni infiltrativas evidentes.

Impresión:
Sin evidencias de tromboembolismo pulmonar y sin hallazgos de significado patológico.